Tomografía computada de tórax
Hallazgos: Árbol tráqueo bronquial principal permeable. Grandes vasos mediastínicos de calibre y trayecto normal. Ateromatosis calcificada aórtica. No es identifican focos de condensación ni nódulos pulmonares sospechosos. No se observa derrame pleural. No se identifican adenopatías mediastínicas. Silueta cardiaca de tamaño normal. No se identifican lesiones óseas torácicas destructivas.
Impresión diagnóstica: Ateromatosis calcificada aórtica.